Informe de TC de tórax
Descripción de hallazgos: Árbol tráqueo-bronquial principal permeable. No se identifican imágenes de condensación. Retículo intralobulillar de distribución periférica y con gradiente ápico-basal, asociado a escasas bronquiolectasias por tracción las cuales se ubican en los segmentos basales posteriores de ambos lóbulos inferiores. No se observa derrame pleural ni nódulos mayores a 4 mm.No se observan áreas de panalización Corazón de tamaño normal. Pericardio sin alteraciones. Grandes vasos mediastínicos de trayecto y calibre conservado. Discretas placas de ateroma cálcicas en inicio de arteria carótida común derecha. LInfonodos mediastínicos sin cambios.
Impresión diagnóstica: Signos de enfermedad pulmonar difusa, con escasos elementos de fibrosis, sin variaciones significativa respecto al estudio disponible de Septiembre de 2014.